Hallazgos: Árbol tráqueo-bronquial principal permeable. No se observa imágenes de condensación ni nódulos mayores a 4 mm. Superficies pleurales y pericardio sin alteraciones. Corazón de tamaño normal. Grandes vasos mediastínicos de calibre y trayecto normales. Catéter reservorio subclavio izquierdo con extremo distal en tronco venoso braquiocefálico izquierdo. No se observa linfonodos mediastínicos aumentados de tamaño. Esqueleto torácico sin lesiones infiltrativas. Discreta disminución de altura de cuerpos vertebrales dorsales medios, con espondilosis. IMPREISON TOMOGRAFICA: Control de cáncer de colon sin evidencias de diseminación intratorácica.